TC DE TÓRAX

HALLAZGOS:
Vía aérea principal permeable. Engrosamiento de paredes bronquiales bilateral. Opacidades nodulares en vidrio esmerilado periféricas peribroncovasculares en el lóbulo superior derecho y algunos micronódulos en los lóbulos superiores. Respecto a pieloTC de 12 de julio de 2013, ha disminuido significativamente el foco de condensación del lóbulo inferior derecho, persistiendo algunas áreas de relleno alveolar y en vidrio esmerilado y densidades irregulares asociadas a dilatación bronquial. Atelectasias subsegmentarias en lóbulo inferior izquierdo. No se observa derrame pleural ni neumotórax. Aorta de calibre conservado, con placas de ateroma parietales calcificadas. El tronco de la arteria pulmonar mide 32 mm. Corazón de tamaño normal, con calcificaciones en arterias coronarias. Linfonodos mediastínicos de tamaño conservado. Esclerosis de cuerpos vertebrales lumbares superiores y de C7, de naturaleza indeterminada.

IMPRESIÓN:
Control de neumonia de lóbulo inferior derecho, con foco de condensación de menor tamaño. Focos de vidrio esmerilado de aspecto inflamatoriosen los lóbulos superiores, mayores a derecha. Aumento de calibre del tronco de la arteria pulmonar. Ateromatosis cálcica aórtica y de arterias coronarias.